Descripción de hallazgos:
Se logra buena opacificación de la arteria pulmonar y de sus ramas principales. No se observan defectos de llene en el árbol arterial pulmonar compatibles con trombos. Tronco de la arteria pulmonar de 26 mm de diámetro. Cámaras cardiacas de tamaño conservado, con relación VD/VI < 1. No se observan trombos intracavitarios. Calcificaciones coronarias. Pericardio fino, sin derrame. Grandes vasos mediastínicos de calibre conservado. Placas ateromatosas calcificadas aórticas y en los vasos supra aórticos. No se observan linfonodos mediastínicos aumentados de tamaño. Árbol traqueo-bronquial principal permeable. Mejor insuflación pulmonar. Han disminuido significativamente las bandas atelectásicas en ambos lóbulos inferiores, persistiendo bandas más finas en língula, lóbulo medio y ambos lóbulos superiores. Parénquima pulmonar sin focos de condensación. Nódulos sólidos de 5 mm en el língula, sin cambios. Derrame pleural marginal derecho, sin variación. No se observa derrame pleural izquierdo. Fracturas en cuerpos vertebrales T11 y T12 y disminución de altura de la plataforma superior de T10, sin variación.

Impresión:
Examen sin evidencias de tromboembolismo pulmonar. Diminución de las atelectasias en ambas bases pulmonares. Resto del estudio sin nuevos hallazgos.